HALLAZGOS: Árbol traqueobronquial principal permeable. Secreciones escasas en el lumen de la tráquea y bronquios fuentes. Extenso enfisema pulmonar bilateral de predominio hacia las bases, con múltiples bulas, destacando en relación a los segmentos basal anterior y lateral una bula de 11.2 cm, de leve menor tamaño que en examen anterior (previo 13.6 cms), de paredes engrosadas hipercaptantes, con disminución del componente líquido al interior de la bula. Destaca en su porción anterior una imagen con densidad de partes blandas, de 31 x 44 x 27 mm, rodeada por una semiluna de gas, que no ha variado en tamaño con respecto a examen previo, que podría corresponder a un aspergiloma. Atenuación en mosaico con disminución de calibre de los vasos en las áreas de menor atenuación sin cambios. Opacidad nodular sólida de 22 mm en segmento apicoposterior del LSI sin cambios (imagen 31). Superficies pleurales y pericardio sin alteraciones. Corazón de tamaño normal con relación VD/VI mayor a 1. Calcificaciones coronarias. Aumento de calibre del tronco de la arteria pulmonar hasta 34 mm. Aorta de calibre y trayecto conservados. Leve Ateromatosis cálcica aórtica. Adenopatías subcarinales y peri esofágicas aumentadas de tamaño, hasta 13 mm., sin cambios. No se observan lesiones óseas traumáticas ni destructivas en el esqueleto toráxico.
IMPRESIÓN DIAGNÓSTICA: Severo enfisema buloso pulmonar bilateral. Bulas sobreinfectadas en LID de menor tamaño que en examen previo en base a su componente líquido, con imagen sugerente de aspergiloma. Resto del examen sin variaciones significativas con respecto al previo.